Tomografía computada de tórax

Hallazgos:
Árbol traqueo bronquial principal permeable. Pulmones sin imágenes de condensación. Mínimo enfisema centrolobulillar y paraseptal. Nódulos de hasta 4 mm en segmento posterior del lóbulo superior derecho (imagen 71), segmento anterior y lingular del lóbulo superior izquierdo (imágenes 89, 99,119) y en segmento basal lateral del lóbulo inferior izquierdo (imagen 156). Superficies pleurales y pericardio sin alteraciones. Grandes vasos mediastínicos de trayecto y calibre normales. Ateromatosis cálcica de vasos supraaórticos. Calcificación de arterias coronarias. Corazón de tamaño normal. No se observa linfonodos mediastínicos aumentados de tamaño. Esqueleto torácico sin lesiones traumáticas ni destructivas. Catéter central izquierdo con extremo distal en vena cava superior.

Impresión:
Pequeños nódulos pulmonares bilaterales de naturaleza indeterminada. Mínimo enfisema pulmonar. Ateromatosis cálcica coronaria y de vasos supraaórticos.